Descripción de hallazgos: Vía aérea principal permeable. No se observa focos de condensación ni nódulos pulmonares sospechosos, tampoco signos de enfermedad pulmonar intersticial. Opacidad en banda de aspecto residual en el segmento posterior del lóbulo superior derecho. No se identificó derrame pleural. Grandes vasos mediastínicos permeables y de calibre conservado. Corazón de tamaño normal, no se observa derrame pericárdico. No se identificaron adenopatías ni lesiones óseas.
Impresión diagnóstica: Sin hallazgos patológicos.